Informe de TC de tórax

Hallazgos:
Árbol traqueobronquial principal permeable. No identifico focos de condensación ni nódulos pulmonares sospechosos. Fina banda atelectásica subsegmentaria basal izquierda. No se observa derrame pleural ni neumotórax. Corazón de tamaño normal. No se identifica derrame pericárdico. Grandes vasos mediastínicos de calibre normal. Placas de ateroma calcificadas aórticas de arterias coronarias y de vasos supraaórticos. Linfonodos mediastínicos de tamaño normal. Pequeña calcificación de 3 mm adyacente a la apófisis espinosa de D7, que impresiona de aspecto secuelar. No identifico otras lesiones óseas sustitutivas ni traumáticas evidentes.

Impresión:
Calcificación adyacente a la apófisis espinosa de D7 que impresiona de aspecto secuelar.